Informe de TC de tórax
Hallazgos: Árbol traqueo bronquial principal permeable. En el parénquima pulmonar no observo focos de condensación ni masas pulmonares. Nódulo densamente calcificado de 5 mm en el segmento superior del lóbulo superior derecho. Atelectasia pasiva de la porción dependiente de ambos lóbulos inferiores. Pequeño nódulo no calcificado de 5 mm en segmento basal posterior del lóbulo inferior derecho. Derrame pleural bilateral, de leve cuantía, sin signos de estar loculado. Aorta torácica levemente elongada, con extensas calcificaciones del arco y la arteria descendente. Arteria pulmonar de calibre normal. Corazón de tamaño normal. Se observan numerosos linfonodos mediastínicos en la ventana aortopulmonar y paratraqueales inferiores. Calcificaciones del plano valvular aórtico y arterias coronarias. Esófago torácico de características normales.
Impresión: Sin evidencias de neumonia. Pequeño nódulo pulmonar de aspecto indeterminado del lóbulo inferior derecho. Derrame pleural bilateral de leve cuantía. Adenopatías mediastínicas.